TOMOGRAFÍA COMPUTADA DE TÓRAX

HALLAZGOS:
Árbol tráqueo-bronquial principal permeable. Grandes vasos mediastínicos de trayecto y calibre normal. Ateromatosis cálcica aórtica. Pulmones sin imágenes de condensación. Enfisema paraseptal leve, de predominio en lóbulos superiores, sin cambios. Nódulos pulmonares bilaterales de hasta 5 mm, sin cambios con respecto a examen previo. No se observa derrame pleural. No se observa linfonodos mediastínicos aumentados de tamaño. Corazón de tamaño normal.

IMPRESIÓN DIAGNÓSTICA:
Control de nódulos pulmonares sin variación con respecto a examen previo. Enfisema pulmonar. Ateromatosis cálcica aórtica.